Tomografía computada de tórax

Hallazgos:
Condensaciones pulmonares multifocales bilaterales periféricas y peribroncovasculares. Estas se asocian a un patrón micronodular perilinfático (compromiso centro lobulillar y subpleural) y septos engrosados en las bases. Las imágenes de condensación presentan broncograma aéreo y algunas son de configuración nodular. En el mediastino se observa linfonodos discretamente aumentados de tamaño en situación paratraqueal. En mediastino anterior se observa también algunos linfonodos discretamente aumentados de tamaño y un tejido con densidad de partes blandas que posiblemente corresponde a timo. No se observa derrame pleural. Las estructuras vasculares mediastínicas no presentan alteraciones. Cámaras cardiacas de tamaño dentro de rangos normales.

Impresión diagnóstica:
Enfermedad pulmonar multifocal asociado a patrón micronodular perilinfatico. Considerar entre los diagnósticos diferenciales linfoma pulmonar o manifestación atípica de Sarcoidosis. El compromiso mediastínico anterior puede corresponder a una hiperplasia tímica.